Informe de TC de tórax

Hallazgos:
El árbol tráqueo bronquial principal se observa permeable y de calibreconservado. Finas opacidades lineales apicales derechas compatibles con pequeñas bandas fibrosas. Resto del parénquima pulmonar sin alteraciones. Ateromatosis cálcica aórtica y coronaria. Corazón de tamaño normal. Leve derrame pericárdico. No observo derrame pleural. No observo linfonodos mediastínicos aumentados de tamaño. Fractura del aspecto anterior del quinto arco costal con un desplazamiento de 1 mm. En los cortes inferiores que incluye el abdomen se observa imágenes hipodensas de aspecto quístico en relación a hígado y ambos riñones, el de mayor tamaño de aproximadamente 7.5 cm. en el riñón izquierdo.

Impresión:
Fractura del aspecto anterior del quinto arco costal, con mínimo desplazamiento. Leve derrame peri cárdico Ateromatosis cálcica aórtica y coronaria. Imágenes de aspecto quístico en hígado y riñones.